TC de tórax
Hallazgos: Vía aérea principal permeable. Atelectasias bibasales. Foco de vidrio esmerilado en el segmento anterior del lóbulo superior izquierdo. No se observa focos de condensación ni nódulos sospechosos. Leve enfisema paraseptal y centrolobulillar. No se observa derrame pleural. Aumento de calibre del tronco de la arteria pulmonar hasta 35 mm. Numerosas imágenes hiperdensas endovasculares en ramas segmentarias y subsegmentarias de la arteria pulmonar bilaterales, compatibles con material de fijacioón vertebral embolizado. También a material hiperdenso en venas vertebrales derechas. Placas de ateroma calcificadas parietales aórticas. Corazón de tamaño conservado. No se observa adenopatías mediastínicas. Fracturas costales izquierdas anteriores y posteriores, con signos de consolidación en evolución. Acuñamientos vertebrales múltiples dorsales y lumbares, con cemento en algunos cuerpos vertebrales.
Impresión: Atelectasias bilaterales. Foco de vidrio esmerilado en el lóbulo superior izquierdo de aspecto inflamatorio. Leve enfisema pulmonar. Dilatación del tronco de la arteria pulmonar sugerente de hipertensión pulmonar. Embolia pulmonar bilateral de cemento vertebral. Ateromatosis aórtica.